Descripción de hallazgos: Adecuado contraste de la arteria pulmonar y sus ramas principales. No se observa defectos de llene sugerentes de trombos. Tronco de la arteria pulmonar de calibre normal. Corazón de tamaño conservado, con adecuada relación entre sus cámaras. No se observa derrame pericárdico. Aorta torácica de calibre normal, con algunas placas de ateroma parcialmente calcificadas. Linfonodo paraaórtico izquierdo de 9 mm. No se observa derrame pleural. Vía aérea principal permeable. No se observa focos de condensación. Imágenes aisladas de enfisema paraseptal. Finas opacidades en vidrio esmerilado subpleurales bibasales. No se observa nódulos pulmonares sospechosos. Esqueleto torácico sin lesiones destructivas.
Impresión: Sin evidencias de tromboembolismo pulmonar. Leve ateromatosis aórtica. Tenue vidrio esmerilado subpleural bilateral, inespecífico, puede ser de origen hipoventilatorio o traducir enfermedad pulmonar difusa inicial. Pequeña adenopatía paraaórtica izquierda, inespecífica.